Tomografía computada de tórax

Hallazgos:
Tráquea y bronquios principales permeables. Engrosamiento bronquial difuso. Bronquiectasias cilíndricas bilaterales en ambos lóbulos inferiores, asociado a disminución de volumen y atelectasia parcial de los segmentos basales de lóbulo inferior derecho y del lóbulo inferior izquierdo. Moderado a severo enfisema pulmonar centrolobulillar confluente y moderado paraseptal, de predominio en ambos lóbulos superiores, donde se observan bulas enfisematosas bilaterales de hasta 42 mm. No se identifican focos de condensación. Bandas atelectásicas bilaterales, más abundantes en lóbulo medio, língula y ambos lóbulos inferiores. Escasas opacidades reticulares periféricas, inespecíficas. No se observa panalización. Nódulos pulmonares sólidos bilaterales, los de mayor tamaño de entre 7 y 9 mm,. A modo de ejemplo en lóbulo superior derecho (imagen 133, 170) en lóbulo medio (imagen 219) en lóbulo inferior derecho (imagen 276) y en lóbulo inferior izquierdo (imagen 251). No se observa derrame pleural ni pericárdico. Grandes vasos del mediastino de calibre conservado. Placas ateromatosas calcificadas aórticas y en vasos supraaórticos. Corazón de tamaño conservado. Calcificaciones en vasos coronarios. No se identifican linfonodos mediastínicos mayores de 10 mm. Pequeñas linfonodos retrocrurales y periesofágicos de hasta de hasta 7 mm. Esqueleto torácico sin lesiones de aspecto destructivo ni infiltrativo evidentes., nueva

Impresión diagnóstica:
Moderado a severo enfisema pulmonar, con bullas biapicales. Nódulos pulmonares bilaterales de naturaleza indeterminada. Ateromatosis aortocoronaria y de vasos supraaórticos.